Tomografía computada de tórax

Descripción de hallazgos:
Vía aérea principal permeable. No se observa focos de condensación ni nódulos pulmonares sospechosos. Atelectasias subsegmentarias bibasales. No se observa derrame pleural ni neumotórax. Grandes vasos mediastínicos permeables y de calibre normal. Corazón de tamaño normal. No se observa derrame pericárdico. Linfonodos mediastínicos de tamaño normal. Acuñamiento del cuerpo vertebral T6. Adecuado alineamiento del muro posterior vertebral.

Impresión:
Acuñamiento del cuerpo vertebral T6, que puede traducir lesión traumática aguda.